TC DE TÓRAX

HALLAZGOS:
Árbol traqueo-bronquial principal permeable. Pulmones sin imágenes de condensación. Engrosamientos pleuropulmonares descrito previamente sin cambios significativos. Nódulo pulmonar sólido de 9 mm, ubicado en el segmento apical del lóbulo superior derecho (imagen 74). Nódulo sólido de 3 mm en el segmento posterior del mismo lóbulo (imagen 100). Ambos sin cambios respecto a examen previo. Nódulos pulmonares calcificados bilaterales, benignos, sin modificaciones significativas. Superficie pericárdica sin alteraciones. Corazón de tamaño normal. Grandes vasos mediastínicos de trayecto y calibre normales. No se observa linfonodos mediastínicos aumentados de tamaño. Esqueleto torácico sin lesiones traumáticas ni infiltrativas evidentes. Nódulos hipodensos hepáticos en el segmento II y VI, de aspecto quístico, de 8 y 12mm de diámetro en su eje mayor, respectivamente, sin cambios significativos.

IMPRESIÓN:
Nódulo pulmonar apical derecho, de naturaleza indeterminada, sin variaciones.